Hallazgos:
Examen técnicamente adecuado, con buena opacificación de las arterias pulmonares y de sus ramas. No se observa defectos de llene en el árbol arterial pulmonar compatibles con trombos. Tronco de la arteria pulmonar de 28 mm de diámetro. Tamaño cardiaco normal. Restantes vasos mediastínicos de calibre y trayecto normales. No se observa linfonodos mayores a 10 mm de diámetro en el mediastino. Superficies pleurales y pericárdica normales. Árbol traqueo-bronquial principal permeable. Bronquiectasias cilíndricas aisladas en el segmento basal posterior del lóbulo inferior derecho. Pulmones adecuadamente insuflados, no se observa condensaciones pulmonares. Pequeño nódulo pulmonar sólido de 4 mm en el segmento basal lateral del lóbulo inferior derecho. No se observa nódulos de aspecto sospechoso. En la parte visible del abdomen, estomago con cambios post-quirúrgicos de manga gástrica, con pequeña hernia hiatal por deslizamiento y pequeño quiste hepático.

Impresión:
Examen sin evidencias de tromboembolismo pulmonar. Pequeña hernia hiatal por deslizamiento. Bronquiectasias basales derechas.